DESCRIPCIÓN DE HALLAZGOS: Tráquea y bronquios principales permeables y de calibre normal. En el pulmón derecho se observan opacidades en vidrio esmerilado en el segmento apical del lóbulo superior derecho. En el segmento posterior de este lóbulo gran parte del lóbulo inrferior se aprecia en relleno alveolar que se distribuye tanto en las regiones centrales como periféricas. En el lóbulo medio se observa principalmente un patrón en vidrio esmerilado y retículo intralobulillar. En el pulmón izquierdo se observa extensas áreas de aumento de densidad en vidrio esmerilado con retículo intralobulillar, más confluente en la língula, donde adquiere características de relleno alveolar. Grandes vasos de calibre y configuración normal. Vía venosa con extremo en vena cava. Corazón de tamaño conservado No se observan linfonodos hiliares o mediastínicos aumentados de tamaño. Tubo traqueal cercano a la carina. No se observa derrame pericárdico.
IMPRESIÓN DIAGNÓSTICA: Las opacidades pulmonares descritas son compatibles con distress respiratorio. Los focos de relleno alveolar descritos especialmente a derecha pueden corresponder a compromiso infeccioso pulmonar. Leve derrame pleural bilateral. Tubo traqueal cercano a la carina.